Descripción de hallazgos: Leve artefacto por movimiento respiratorio. No se aprecia lesiones óseas traumáticas ni destructivas en el esqueleto torácico. No se identifica derrame pleural, ni neumotórax. Árbol traqueobronquial principal permeable. Parénquima pulmonar sin imágenes de condensación ni nódulos sospechosos. Algunos nódulos pequeños calcificados, de aspecto benigno. Banda atelectásica basal izquierda. Corazón de tamaño normal. Pericardio sin alteraciones. Grandes vasos mediastínicos de trayecto y calibre normales. No se observa linfonodos mediastínicos aumentados de tamaño.
Impresión: Examen sin hallazgos patológicos.